TC de tórax

Hallazgos:
Árbol traqueo bronquial principal permeable. Nódulo de 4 mm de diámetro en el segmento ápico posterior del lóbulo superior izquierdo. Nódulo de 3,9 mm de diámetro en el segmento anterior del lóbulo superior derecho. Nódulo de 3,9 mm en el diámetro en el segmento posterior del superior derecho. Nódulo de 3 mm de diámetro en el segmento superior del lóbulo inferior derecho. Nódulo de 2,6 mm de diámetro en el segmento superior del lóbulo inferior izquierdo. Nódulo de 3,9 mm de diámetro en el segmento superior del lóbulo inferior izquierdo. Nódulo de 3 mm de diámetro en el segmento basal posterior del lóbulo inferior izquierdo. Nódulo periférico de 4,8 mm de diámetro en el segmento basal lateral del lóbulo inferior derecho. Nódulo en vidrio esmerilado de 7 mm de diámetro en el segmento basal posterior del lóbulo inferior izquierdo. Nódulo de 2,8 mm de diámetro en el segmento lingular inferior. Las estructuras vasculares mediastínicas no presentan alteraciones salvo algunas placas calcificadas en las paredes aórticas. No se observa linfonodos mediastínicos aumentados de tamaño. Cámara cardiaca de tamaño normal. Calcificaciones en arterias coronarias. Banda atelectásica en el lóbulo medio. Nódulo calcificado de 5 mm de diámetro en el segmento lateral del lóbulo medio.

Impresión diagnóstica:
Pequeños nódulos pulmonares de naturaleza indeterminada.